Descripción de hallazgos: Vía aérea principal permeable, con algunas secreciones en bronquio fuente izquierdo. Tubo traqueal bien posicionado. Ha aumentado la atelectasia de los lóbulos inferiores. No se observa focos de condensación. Derrame pleural bilateral leve, discretamente mayor que en examen previo. No se observa neumotórax. Corazón y restantes estructuras del mediastino sin cambios. Catéter central yugular derecho con extremo distal en vena cava superior. Sonda enteral avanzada a estómago. Resto sin cambios significativos.